Tomografía computada de tórax
Hallazgos: Árbol traqueo-bronquial principal permeable. Pulmones sin imágenes de condensación. Varios pequeños nódulos pulmonares sólidos bilaterales, los de mayor tamaño miden 4 mm, en ubicación subpleural en el segmento apicoposterior del LSI (imagen 108) y en el segmento basal lateral del LID (imagen 258), respectivamente. Superficies pleurales y pericárdica sin alteraciones. Corazón con leve aumento de tamaño de cámaras izquierdas. Grandes vasos mediastínicos de trayecto y calibre normales. No se observa linfonodos mediastínicos aumentados de tamaño. En el proceso transverso izquierdo de T9, se identifica una alteración de la estructura ósea predominantemente esclerótica, insuflativa, sin componente de partes blandas asociado. No se identifica otras lesiones en el esqueleto torácico. Granulomas calcificados esplénicos.
Impresión: Pequeños nódulos pulmonares bilaterales, de naturaleza indeterminada. Lesión ósea de la apófisis transversa izquierda de T9, inespecífica. Cardiomegalia leve.